Tomografía computada de tórax
Hallazgos: Árbol tráqueo-bronquial principal permeable. Grandes vasos mediastínicos de trayecto y calibre normal. Pulmones bien insuflados. Opacidad nodular de 7 mm en segmento anterior del LSD. Banda atelectásica en el lóbulo medio en relación a ascenso diafragmático. No se observa derrame pleural. No se observa linfonodos mediastínicos aumentados de tamaño. Corazón de tamaño normal.
Impresión: Opacidad nodular derecha de aspecto benigno. Banda atelectásica subsegmentaria en el lóbulo medio.